Tomografía computada de tórax

Hallazgos:
Via aérea: sin alteraciones. Pulmon: bandas atelectasicas en el lobulo superior izquierdo, sin variaciones. Nódulos de 3 mm de diámetro en el lobulo medio Mediastino: aumento de tamaño de las adenopatías paratraqueales derechas. La mayor mide 2,7 cm . También se observa aumento de tamaño de las adenopatías retrocrurales, la mayor mide 2,1 cm. Adenopatía de la cadena mamaria izquierda, de 1,3 cm de diámetro. Grandes vasos mediastínicos sin alteraciones. Corazón de tamaño y configuración normal.

Impresión:
Adenopatías mediastínicas (han aumentado de tamaño con respecto a examen previo). Pequeños nódulos pulmonares de naturaleza indeterminada.